TOMOGRAFÍA COMPUTADA DE TÓRAX
DESCRIPCIÓN DE HALLAZGOS: Tráquea y bronquios principales permeables. No se observa foco de condensación pulmonar. Nódulos pulmonares sólidos bilaterales de distribución azarosa, algunos de bordes espiculados, de distintos tamaños, que varían entre 1 y 17 mm. Tenue retículo subpleural bilateral. Superficie pleural sin alteraciones, no se observa derrame. Pericardio fino. Calcificaciones coronarias. Corazón de tamaño normal. Grandes vasos mediastínicos de trayecto y calibre normal. Placas de ateroma parcialmente calcificadas aórticas. Adenopatías mediastínicas paratraqueales superiores e inferiores derechas, paracardíacas y paraesofágicas derechas de hasta 14 mm. Algunos linfonodos hiliares derechos calcificados. Nódulo tiroideo derecho parcialmente calcificado de 13 mm. Extensos cambios degenerativos en columna dorsal. No se observan lesiones óseas infiltrativas ni traumáticas evidentes.
IMPRESIÓN: Patrón nodular pulmonar bilateral y adenopatías mediastínicas compatibles con implantes secundarios. Signos de enfermedad pulmonar intersticial leve. Ateromatosis aortocoronaria. Pequeño nódulo tiroideo derecho.